Tomografía computada de tórax
Hallazgos: Examen técnicamente adecuado, con buena opacificación de la arteria pulmonar y sus ramas. No se observa defectos de llene en el árbol arterial pulmonar compatibles con trombos. El tronco de la arteria pulmonar mide 25 mm de diámetro. Cámaras cardíacas de tamaño conservado, con relación VD / VI <1. Pericardio y superficie pleural sin alteraciones. Árbol traqueobronquial principal permeable. No se observan imágenes de condensación ni nódulos pulmonares sospechosos. No se observan adenopatías mediastínicas. Esqueleto torácico sin lesiones de aspecto agresivo.
Impresión: Examen sin evidencia de trombo embolismo pulmonar.